Hallazgos:
Árbol traqueo-bronquial principal permeable. Pulmones adecuadamente insuflados, sin imágenes de condensación. Se aprecia nódulo sólido de 7 mm en el segmento basal lateral del LID. Tenues opacidades en vidrio esmerilado parchadas bilaterales. Áreas de opacidades en vidrio esmerilado basales bilaterales, de aspecto hipovenmtilatorio. Superficies pleurales y pericardio sin alteraciones. Corazón de tamaño normal. Grandes vasos mediastínicos de trayecto y calibre normales. No se observan linfonodos mediastínicos aumentados de tamaño. Esqueleto torácico sin lesiones.

Impresión diagnóstica:
Nódulo sólido en el segmento basal lateral del LID, de naturaleza indeterminada. Tenues opacidaes en vidrio esmerilado bilaterales, inespecíficas.